TC DE TÓRAX

HALLAZGOS:
Árbol traqueo-bronquial principal permeable. Pulmones adecuadamente insuflados, sin imágenes de condensación. Pequeño nodulo sólido de 3 mm en el LSD (imagen 108) Superficies pleurales y pericardio sin alteraciones. Corazón de tamaño normal. Grandes vasos mediastínicos de trayecto y calibre normales. No se observan linfonodos mediastínicos aumentados de tamaño. Esqueleto torácico sin lesiones.

IMPRESIÓN DIAGNÓSTICA:
Pequeño nódulo de naturaleza indeterminada en el LDS.